TC DE TÓRAX

HALLAZGOS:
Árbol traqueo-bronquial principal permeable. Pulmones sin imágenes de condensación. Nódulo pulmonar ubicado en segmento apical del LSD, mide 3 mm (imagen 57), nódulo subpleural en el segmento superior del LID, mide 5 mm (imagen 174). Dos nódulos sólidos de 3 (imagen 193) y 7 mm (imagen 230) ubicados en el segmento basal lateral del LII. Superficies pleurales y pericardio sin alteraciones. Corazón de tamaño normal. Vasos mediastínicos de trayecto y calibre normales. No se observa linfonodos aumentados de tamaño. Esqueleto torácico sin lesiones.

IMPRESIÓN:
Pequeños nódulos pulmonares bilaterales de naturaleza indeterminada.